INFORME DE TC DE TÓRAX

HALLAZGOS:
Árbol traqueo bronquial principal permeable, con calcificación de cartílagos traqueobronquiales. Los focos de relleno alveolar descritos previamente en lóbulo medio y língula se han resuelto. Los signos de fibrosis de predominio subpleural y en lóbulos superiores, con retículo intralobulillar, algunas áreas de vidrio esmerilado, retracción del parénquima en lóbulos superiores, bronquiectasias y bronquiolectasias por tracción difusas de varices sin variaciones significativas en cuanto a su extensión. No se observa panalización. Foco de condensación de límites mal definidos en relación a las cisuras, de 25 mm aproximadamente a derecha y de 15 mm a izquierda, sin cambios. Material de sutura en el pulmón derecho. No se observa derrame pleural. Grandes vasos mediastínicos de trayecto y calibre conservados. Calcificaciones parietales aórticas y de arterias coronarias. Corazón de tamaño normal. Pericardio sin alteraciones Adenopatías mediastínicas descritas previamente han disminuido de tamaño, la de mayor tamaño subaórtica mide 9,5 mm (13 mm previamente). Fractura por aplastamiento de T7 y signos degenerativos de columna dorsal con hipercifosis.

IMPRESIÓN:
Fibrosis pulmonar, sin caracteres tomográficos de especificidad, estable respecto a examen previo. Resolución de los focos de condensación de lóbulo medio y língula. Disminución de tamaño de las adenopatías mediastínicas. Resto sin variaciones significativas.